Descripción de hallazgos: Examen limitado por movimientos respiratorios. No se observan focos de condensación. Extensas bullas subpleurales en el vértice derecho. Finas bandas atelectásicas bilaterales. Superficies pleurales y pericardio sin alteraciones. Corazón de tamaño normal. Grandes vasos de trayecto y calibre normales. Algunas placas calcificadas de ateroma en cayado aórtico. No se observan linfonodos mediastínicos mayores a 10 mm. Espondilosis dorsal, esqueleto torácico sin lesiones traumáticas ni infiltrativas.
Impresión: Sin hallazgos de significado patológico en parénquima pulmonar. Ateromatosis aórtica.